INFORME DE TC DE TÓRAX
DESCRIPCIÓN DE HALLAZGOS: Cambios postquirúrgicos a nivel del opérculo torácico, caracterizados por aumento de densidad tejido adiposo y escasa burbujas de gas, sin conformar una colección. No se demostró masas mediastínicas, en especial el timo es de aspecto normal. Imagen redondeada con densidad de partes blandas ubicada posterior a la arteria subclavia derecha, y postero lateral derecha respecto a la tráquea, de 12 mm. Tráquea y bronquios principales permeables, aorta torácica de calibre normal, con ateroma mixto de arco y segmento descendente. Los troncos supraaórticos permeables, tortuosos. Arteria pulmonar de calibre conservado. Corazón de tamaño normal. Leve derrame pericárdico. Derrame pleural bilateral de leve cuantía. Tráquea y bronquios principales permeables, pulmones poco insuflados con atelectasia pasiva parcial de segmentos basales de ambos lóbulos inferiores.
IMPRESIÓN: La imagen descrita posterior a arteria subclavia derecha y lateral derecha de la tráquea plantea diagnostico diferencial entre adenopatía y tejido paratiroideo ectópico de acuerdo con los antecedentes. Cambios postquirúrgicos en el opérculo torácico.